Informe de TC de tórax

Descripción de hallazgos:
Artefacto de movimiento respiratorio, que degrada la calidad de la imagen. Vía área principal permeable. Focos de relleno alveolar bilaterales de distribución en parche que comprometen los lóbulos superiores y el lóbulo medio. Atelectasia parcial de los lóbulos inferiores y atelectasias subsegmentarias en el lóbulo medio. Leve engrosamiento septal pulmonar basal y del intersticio axial. No se observa nódulos pulmonares sospechosos. Derrame pleural bilateral, moderado a derecha y leve a izquierda, con densidad de líquido. Grandes vasos mediastínicos de trayecto y calibre conservados, con placas de ateroma parietales parcialmente calcificadas aórticas y en troncos supraaórticos. Corazón aumentado de tamaño, con extensas calcificaciones en los planos valvulares mitral y aórtico. Derrame pericárdico severo, con bolsillo de hasta 19 mm. Algunos linfonodos mediastínicos menores de 10 mm. Pequeño nódulo hipodenso de 4 mm en el lóbulo tiroideo izquierdo.

Impresión diagnóstica:
Compromiso alveolar bilateral compatible con neumonía multifocal. Derrame pleural bilateral mayor a derecha. Severo derrame pericárdico. Cardiomegalia y signos de valvulopatía mitro-aórtica. Ateromatosis cálcica aórtica y de troncos supraaórticos.